Tomografía computada de tórax
Hallazgos: Traquea y bronquios principales permeables. Pulmones regularmente expandidos, sin evidencias de consolidación ni enfermedad intersticial. Corazón aumentado de tamaño con hipertrofia del ventrículo izquierdo, abundante calcificación de la mitad inferior del anillo valvular mitral. Calcificaciones coronarias de predominio en las ramas descendente anterior y circunfleja. Aumento de calibre de la arteria pulmonar, que alcanza 32 mm a nivel del tronco. Aorta torácica de calibre normal. Cantidad fisiológica líquida en el saco pericárdico que no muestra realce ni calcificaciones de las hojas del pericardio. No se observa derrame pleural.
Impresión: Estudio sin evidencias de realce ni engrosamiento pericárdico. Signos de hipertensión pulmonar. Importante hipertrofia concéntrica del ventrículo izquierdo, signos de valvulopatía mitral.